Tomografía computada de tórax
Hallazgos: Adecuado contraste en arteria pulmonar y ramas principales. Arteria pulmonar y sus ramas lobares y segmentarias permeables, de calibre y trayecto conservados, sin imágenes intraluminales sugerentes de trombos. Diçametro de arteria pulmonar a nivel de su bifurcación 2,4 cm. Aorta de trayecto y calibre normales, permeable. Cavidades cardíacas de características habituales. Tráquea y bronquios principales permeables. Parénquima pulmonar de transparencia normal. Pequeña atelectasia lienal en el segmento lateral del lóbulo medio. No se observan nódulos ni focos de condensación No se observa derrame pleural ni neumotorax
Impresión: Exámen sin signos evidencias de TEP.